HALLAZGOS: Masa infiltrativa mal delimitada, con densidad de partes blandas que ocupa el mediastino en la región supraaórtica, aorto pulmonar paratraqueal y subcarinal insinuándose hacia el hilio pulmonar izquierdo. Derrame pleural izquierdo de moderada cuantía, derrame pericárdico leve. Abundantes adenopatías aunque no confluentes en ambas regiones axilares. La aorta torácica a nivel del arco se ve completamente rodeada por la masa de partes blandas recién descrita, sin embargo es permeable y de calibre normal al igual que los troncos supraaórticos, moderados cambios ateromatosos en el arco aórtico y la subclavia izquierda. Arteria pulmonar de calibre normal y permeable. Corazón de tamaño conservado. Abundantes calcificaciones en las arterias coronarias. Tráquea y bronquios centrales de calibre normal, pulmones regularmente insuflados, atelectasia parcial de la língula y lóbulo inferior izquierdo, algunas opacidades sugerentes de foco de impactación mucosa en el segmento anterior del lóbulo superior derecho.
IMPRESIÓN: Masa mediastínica compatible con cuadro linfoproliferativo. Adenopatías axilares bilaterales en este mismo contexto. Derrame pleural izquierdo moderado y derrame pericárdico leve. Ateromatosis aórtica y coronaria.